HALLAZGOS: Tráquea y bronquios principales permeables. No se observan focos de condensación. Enfisema centro acinar de predominio en lóbulo superiores. Atelectasias bi basales subsegmentarias de predominio derecho. Nódulo pulmonar de bordes irregulares que mide 4 mm y se ubica en el segmento anterior del lóbulo superior izquierdo (Imagen 33). Nódulo sólido de 9 mm en segmento superior de la língula (Imagen 60). Nódulos calcificados bilaterales menores de 3 mm. Cardiomegalia. Grandes vasos mediastínicos de calibre y trayecto conservado. Ateromatosis aorto coronario y de vasos supra aórticos. Linfonodos mediastínicos e hiliares menores a 10 mm en su eje menor. Lesión quística de la cola del páncreas de 35 m de diámetro
IMPRESIÓN: Sin evidencias de foco pulmonar. Enfisema pulmonar leve. Dos nódulos pulmonares en LSI de naturaleza indeterminada. Cardiomegalia. Lesión quística de la cola del páncreas. Si clinicamente se justifica puede estudiarse con RM.